Tomografía computada de tórax
Descripción de hallazgos: Árbol traqueo-bronquial principal permeable. Engrosamiento difuso de las paredes bronquiales. No se observa imágenes de condensación. Nódulo pulmonar de 3 mm en el segmento apical del lóbulo superior derecho (imagen 83), pudiera corresponder a impactación mucosa. No se observa nódulos sospechosos. Superficies pleurales y pericardio sin alteraciones. Corazón de tamaño normal. Grandes vasos mediastínicos de trayecto y calibre normales. No se observa linfonodos mediastínicos aumentados de tamaño. Linfonodos axilares derechos levemente aumentados de tamaño hasta 15 mm. Esqueleto torácico sin lesiones traumáticas ni destructivas. Disminución difusa de la densidad hepática.
Impresión: Pequeñas adenopatías axilares derechas, inespecíficas. Esteatosis hepática difusa.